Informe de TC de tórax

Hallazgos:
Examen técnicamente adecuado, con buena opacificación de la arteria pulmonar y sus ramas. No se observan defectos de lleno en el árbol arterial pulmonar compatibles con trombos. Tronco de arteria pulmonar de 28 mm de diámetro. Cámaras cardíacas de tamaño conservado, con relación VD/VI menor a 1. Grandes vasos mediastínicos sin alteraciones. Vía aérea principal permeable. Leve neumomediastino, que se extiende hasta las porciones visibles del cuello, de cauda indeterminada. Extensas opacidades difusas en vidrio esmerilado, de predominio periférico en todos los lóbulos pulmonares. Opacidades condensantes en el segmento posterior del lóbulo superior derecho y ambos lóbulos inferiores, aspecto atelectásicos.. Superficies pleurales y pericardio sin alteraciones. No se observan adenopatías mediastínicas. Abundante circulación colateral intra abdominal. Bazo mide de 148 cm.

Impresión diagnóstica:
Examen sin evidencias para tromboembolismo pulmonar. Opacidades difusas en vidrio esmerilado de predominio periférico, compatibles con neumonía COVID-19. Leve neumomediastino, de cauda indeterminada. Focos de condensación bibasales, aspecto atelectásicos. Esplenomegalia y circulación colateral intraabdominal.